Tomografía computada de tórax

Hallazgos:
Examen técnicamente limitado por escaso aporte de medio de contraste a nivel de ramas segmentarias y abundantes artefactos de movimiento. No se identifica defecto de llene sugerente de trombo en ramas centrales. La relación ventrículo derecho - ventrículo izquierdo es menor a 1. El tronco de la arteria pulmonar se observa de calibre normal. Foco de condensación en ambos lóbulos inferiores. Derrame pleural bilateral laminar. Sonda trans-esofáfica avanzada hasta abdomen. Tubo endotraqueal en posición adecuada. Línea venosa vena yugular derecha con su extremo distal en vena cava superior. Línea venosa subclavia izquierda con su extremo distal en tronco venoso braquio cefálico.

Impresión:
Examen técnicamente insuficiente. No se observa trombo en ramas centrales. No se puede descartar trombo en ramas segmentarias.. Condensación pulmonar de ambos lóbulos inferiores.